TC de tórax
Hallazgos: Árbol traqueo-bronquial principal permeable. Pulmones sin imágenes de condensación. Opacidades lineales y en vidrio esmerilado cicatriciales apicales derechas, sin cambios, de aspecto secuelar post actínico. No se observa nódulos pulmonares sospechosos. Han regresado las escasas opacidades en vidrio esmerilado basales posteriores derechas. Superficies pleurales y pericardio sin alteraciones. Corazón de tamaño normal. Leve cantidad líquido pericárdico. Ateromatosis calcificada aórtica. No se observa adenopatías hiliares o mediastínicas. Esqueleto torácico sin lesiones destructivas ni infiltrativas evidentes. Clips quirúrgicos mamarios derechos. Menor calibre de la vena yugular interna derecha en relación con catéter de quimioterapia, cuyo extremo distal se encuentra en la vena cava inferior intrahepática. Reservorio pectoral derecho.
Impresión: Examen sin evidencia de diseminación torácica. Extremo distal del catéter de quimioterapia en vena cava inferior. Resolución del vidrio esmerilado del lóbulo inferior derecho.